Tomografía computada de tórax

Hallazgos:
Artefacto de movimiento respiratorio. Adecuado contraste de arteria pulmonar y ramas principales. No se observa defectos de llene sugerentes de trombos. El tronco de la arteria pulmonar mide aproximadamente 32 mm, con asimetría de sus ramas principales, a izquierda de menor tamaño. Cámaras cardíacas de tamaño conservado, con una relación VD-VI menor a 1. Aorta torácica elongada, así como los troncos supraaórticos, con algunas placas de ateroma parcialmente calcificadas. Algunos linfonodos mediastínicos, menores de 10 mm. Menor volumen pulmonar izquierdo, con ascenso del hemidiafragma. Vía aérea principal permeable. Bronquiectasias quísticas en el lóbulo inferior izquierdo. No se observan imágenes de condensación. Bandas densas parenquimatosas en el lóbulo superior izquierdo, asociadas a fenómenos de retracción y focos de engrosamiento pleural, de aspecto residual. Patrón de atenuación en mosaico pulmonar bilateral, más marcado a izquierda, con menor número de estructuras vasculares en las zonas hipodensas. Pequeños nódulos pulmonares de 3 mm en el segmento superior del lóbulo inferior izquierdo. No se observa derrame pleural ni neumotórax. Fractura de aspecto antiguo del 10° arco costal posterior izquierdo. Puente óseo entre 4° y 5° arcos costales anteriores izquierdos.

Impresión:
Examen sin evidencias de tromboembolismo pulmonar. Aumento de calibre de la arteria pulmonar, que puede traducir hipertensión pulmonar. Bronquiectasias izquierdas. Patrón de atenuación en mosaico pulmonar bilateral, que puede estar dado por bronquiolitis constrictiva y/o por hipertensión pulmonar. Cambios de aspecto cicatricial pulmonares izquierdos. Ateromatosis cálcica aórtica y de troncos supraaórticos.